Informe de TC de tórax

Hallazgos:
Tráquea y bronquios de calibre normal, permeables. Pequeños nódulos pulmonares de hasta 2 mm en lóbulo superior derecho (imágenes 106, 132) y en lóbulo medio (imágenes 159, 163 y 200 ). Nódulo de 3 mm en el lóbulo inferior derecho (imagen 237). No se identifican imágenes de condensación. Bandas atelectásicas subsegmentarias bibasales. No se observa derrame pleural. Corazón de tamaño normal. Pericardio fino. Grandes vasos mediastínicos de calibre y trayecto conservados. No se identifican adenopatías en mediastino. Pequeño linfonodo prevascular de 4 mm. No se observa lesiones óseas destructivas en esqueleto torácico. Como hallazgo incidental se observan cambios inflamatorios perivesiculares con pequeña imagen hipodensa de 9mm compatible con un cálculo. Calcificación suprarrenal derecha de aspecto secuelar.

Impresión:
Pequeños nódulos pulmonares, de naturaleza indeterminada. Cambios de aspecto inflamatorio perivesiculares asociado a litiasis, hallazgos que pueden estar en contexto de un proceso inflamatorio agudo.